DESCRIPCIÓN DE HALLAZGOS:
Árbol traqueo-bronquial principal permeable. Pequeño tapón mucoso en bronquio subsegmentario de la língula. No se observa imágenes de condensación ni nódulos pulmonares sospechosos. Mínimo enfisema centrolobulillar. Finas reticulaciones y algunas bronquielectasias por tracción, adyacentes a osteofitos dorsales bajos. Superficies pleurales y pericardio sin alteraciones. Corazón de tamaño normal. Grandes vasos mediastínicos de trayecto y calibre normales. Placas ateromatosas calcificadas de la pared aórtica. No se observa linfonodos mediastínicos aumentados de tamaño. Cambios degenerativos de la columna dorsal. No se observa lesiones óseas infiltrativas. Secuelas de fracturas costales. Muy tenue nódulo hipodenso en el lóbulo tiroideo derecho de 8 mm.

IMPRESIÓN DIAGNÓSTICA:
Ateromatosis aórtica. Pequeño nódulo tiroideo derecho.